Tomografía computada de tórax
Hallazgos: Árbol traqueo-bronquial principal permeable. Alteración de la arquitectura pulmonar, caracterizada por extensas áreas de panalización, bronquiectasias-bronquiolectasias por tracción y retículo subpleural bilateral, todo de predominio periférico y basal. Se observa además aumento de vidrio esmerilado asociado a las zonas de mayor fibrosis. Aumento de tamaño de la lesión quística del segmento apicoposterior del lóbulo superior izquierdo, que actualmente mide 23 mm (antes medía 14 mm). Engrosamiento pleural izquierdo irregular en relación a la lesión descrita y mayor que en el estudio anterior. No se observa derrame. Corazón de tamaño normal. Pericardio sin alteraciones. Grandes vasos mediastínicos de calibre y trayecto conservado. Leve dilatación del tronco arteria pulmonar que mide hasta 32 mm de diámetro. Calcificación del anillo aórtico y placas calcificadas en vasos coronarios. Adenopatías subcarinal derecha de 12 mm, que presenta discreto aumento de tamaño respecto a estudio previo (medía 10 mm). Linfonodo paratraqueal derecho bajo de 9 mm. No se identifican otros linfonodos mediastínicos mayores a 10 mm. No se observan lesiones óseas infiltrativas ni destructivas. Secuelas de fractura antigua en octavo y noveno arco costal posterior derechos. Hígado de forma y tamaño conservados, con disminución de su densidad en lóbulo hepático izquierdo, compatible con infiltración grasa focal. Algunos divertículos colónicos sin signos de complicación.
Impresión diagnóstica: Enfermedad pulmonar difusa con patrón consistente con UIP, con leve aumento del vidrio esmerilado respecto a estudio previo. Aumento de tamaño de la lesión quística pulmonar izquierda asociado a engrosamiento pleural izquierdo irregular, cuyas características sugiere un origen inflamatorio-infeccioso, que incluye una infección por hongos. Parece menos probable origen neoplásico. Leve dilatación del tronco arteria pulmonar. Ateromatosis aortocoronaria.